Informe de TC de tórax

Descripción de hallazgos:
Foco de condensación periférico en el segmento anterior y segmento lingular del lóbulo superior izquierdo con signos de invasión de la pared torácica y del tejido adiposo del mediastino anterior. Se observa compromiso lítico parcial del arco anterior de la quinta costilla izquierda. Se asocia a una pequeña colección pre-esternal de 3,7 cm de diámetro. En ambos lóbulos inferiores y en mayor medida a derecha se observa densidades centro-lobulillares algunas con configuración en árbol en brote compatibles con compromiso infeccioso de la vía aérea pequeña. Derrame pleural bilateral con fenómenos de atelectasia pasiva en el parénquima pulmonar adyacente de los lóbulos inferiores. El árbol tráqueo bronquial principal se observa permeable. En mediastino medio se observa algunos linfonodos discretamente aumentados de tamaño. También se observa un linfonodo aumentado de tamaño en mediastino anterior, de aproximadamente 2,3 cm de diámetro. Drenaje en pared torácica izquierda en la zona de aseo quirúrgico.